Tomografía computada de tórax

Hallazgos:
Patrón reticular centrolobulillar, con zonas de atenuación en vidrio esmerilado, de distribución preferentemente periférica y hacia las bases pulmonares, con bronquiectasia por tracción y escasas formaciones quísticas bibasales, sugerente de enfisema asociado. No presenta cambios significativos con respecto a control previo. Imágenes de enfisema centrolobulillar en los lóbulos superiores. Árbol tráqueo-bronquial principal permeable. Grandes vasos mediastínicos de trayecto y calibre normal. Placas de ateroma calcificadas a nivel del arco aórtico. No se observa derrame pleural. No se observa linfonodos mediastínicos aumentados de tamaño. Corazón de tamaño normal.

Impresión:
Enfermedad pulmonar intersticial difusa con elementos de fibrosis con patron inconsistente con UIP. Por el predominio de vidrio esmerilado, antecedente de tabaquismo considerar Neumonía descamativa en el diagnóstico diferencial.